TC DE TÓRAX

DESCRIPCIÓN DE HALLAZGOS:
Tráquea y vía aérea principal permeables. Pulmones adecuadamente insuflados. No se identifican focos de condensación evidentes. Opacidades lineales en los segmentos posteriores de ambos lóbulos inferiores, de aspecto atelectásico. Pequeño nódulo calcificado de 3 mm. en el segmento posterior del lóbulo superior derecho. Pequeños nódulos de 2 y 3 mm en el LSI. No se identifican linfonodos aumentados de tamaño mediastínico. Corazón de tamaño normal, sin signos de derrame pericárdico.

IMPRESIÓN:
Opacidades lineales bilaterales de aspecto atelectásico. Nódulos pulmonares izquierdos, de naturaleza indeterminada. /addendum 2/23/2012 Addendum done by: GCL Addendum: Se revisa el caso, identificándose múltiples lesiones líticas óseas en los cuerpos vertebrales, en el esternón y costales de la quinta y sexta costilla, donde la lesión lítica es expansiva. Además se observa fractura antigua del arco costal posterior de la novena costilla.